INFORME DE TC DE TÓRAX

HALLAZGOS:
Examen técnicamente adecuado, con buena opacificación de la arteria pulmonar y sus ramas. No se observan defectos de llenado en el árbol arterial pulmonar compatibles con trombos. Tronco de la arteria pulmonar de 32 mm de diámetro. Cámaras cardiacas de tamaño conservado, con relación VD/VI < 1. No se observa derrame pericárdico. Tenues calcificaciones coronarias. Grandes vasos mediastínicos sin alteraciones. Escasa calcificaciones en arco aórtico. . No se observan linfonodos mediastínicos aumentados de tamaño. Superficies pleurales sin alteraciones. Árbol traqueo-bronquial principal permeable. Pulmones adecuadamente insuflados. Múltiples opacidades en vidrio esmerilado y focos de condensación bilaterales, en todos los lóbulos, periféricos y peribroncovasculares, de predominio periférico. No se observan nódulos evidentes. Bandas parenquimatosas subpleurales bibasales. Esqueleto torácico sin lesiones de aspecto agresivo. Leves cambios degenerativos en columna dorsal.

IMPRESIÓN:
Sin evidencias de tromboembolismo pulmonar. Hallazgos altamente sugerentes de neumonía COVID 19. Leve dilatación del tronco de la arteria pulmonar. Escasa ateromatosis aortocoronaria.